TC de tórax
Hallazgos: Tabaquismo crónico. Hallazgos. Vía aérea principal permeable. Engrosamiento difuso de la pared bronquial. No se observa focos de condensación ni nódulos pulmonares de morfología sospechosa. Pequeño nódulo sólido de 4 mm en el segmento basal lateral del lóbulo inferior izquierdo (194). Micronódulos centrolobulillares en vidrio esmerilado en los lóbulos superiores, de predominio periférico. Leve enfisema pulmonar paraseptal y trazas de enfisema centroacinar. No se observa derrame pleural ni pericárdico. Grandes vasos mediastínicos de calibre normal. Calcificaciones parietales en la aorta. Corazón de tamaño normal. Stent en arteria CD. No se observaron adenopatías. Esqueleto torácico sin lesiones de carácter agresivo.
Impresión: Leve enfisema pulmonar y signos de bronquiolitis respiratoria en relación con hábito tabáquico. Ateromatosis aórtica.